Descripción de hallazgos:
Arbol tráqueo bronquial principal permeable. Pulmones adecuadamente insuflados. No observo signos de condensación. Se observa un nódulo de 3 mm en el segmento apical del lóbulo superior derecho. (imagen 39) Superficies pleurales y pericardio sin alteraciones. No se aprecia derrame pleural. Corazón de tamaño normal. Grandes vasos mediastínicos de trayecto y calibre normal. No se observan linfonodos mediastínicos aumentados de tamaño. No hay evidencias de lesiones traumáticas óseas ni destructivas en el esqueleto torácico. Espondilosis dorsal.

Impresión diagnóstica:
Nódulo pulmonar del lóbulo superior derecho, de aspecto indeterminado.